Informe de TC de tórax

Hallazgos:
Vía aérea central principal permeable. Engrosamiento bronquial difuso mayor hacia ambos lóbulos superiores. Opacidades pleuro parenquimatosos apicales bilaterales asociadas a engrosamiento y dilataciones bronquiales cilíndricas, de predominio a derecha y posiblemente cicatriciales. Algunos pequeños nódulos sólidos bilaterales de mayor cuantía en lóbulos superiores y de hasta 3 mm (p.ej. por mencionar algunos en lóbulo superior derecho imágenes: 77, 84, 91 y en lóbulo superior izquierdo imágenes 67, 91,92, 95, 103, 111). No se observan focos de condensación. Bandas atelectásicas en bases pulmonares. Corazón de tamaño normal. Calcificaciones coronarias. Pericardio fino, sin derrame. No se observa derrame pleural. Grandes vasos mediastínicos de calibre y trayecto conservado. Calcificaciones parietales aórticas y en troncos supraaórticos. Linfonodos mediastínicos menores de 10 mm. Esqueleto torácico sin lesiones de aspecto agresivo evidentes. Cambios degenerativos en columna dorsal y fractura de la plataforma superior de T7 con acuñamiento anterior.

Impresión:
Pequeños nódulos pulmonares bilaterales de aspecto indeterminado. Engrosamientos pleuroparenquimatosos y bronquiectasias en ambos ápices pulmonares, de aspecto cicatricial. Ateromatosis aortocoronaria y de vasos supraaórticos.